TOMOGRAFÍA COMPUTADA DE TÓRAX
DESCRIPCIÓN DE HALLAZGOS: Vía aérea principal permeable. Tubo traqueal en posición baja, a 10 mm de la carina. Atelectasia de gran parte de los lóbulos inferiores. Nódulo pulmonar sólido de 7 mm de la língula, sin cambios. Leve enfisema pulmonar. Derrame pleural bilateral de bilateral mayor a derecha, de similar a estudio previo. Grandes vasos mediastínicos permeables y de calibre conservado. Corazón de tamaño normal. Calcificación del plano valvular aórtico y en arterias coronarias. No se observa derrame pericárdico. No se identifica adenopatías mediastínicas. Algunos linfonodos axilares derechos levemente aumentados de tamaño hasta 17 mm. Sonda enteral extremo distal infradiafragmático. Catéter epicutáneo izquierdo con extremo distal en vena cava superior. Secuelas de fracturas de arcos costales anteriores bilaterales.